TC de tórax
Hallazgos: Examen técnicamente adecuado, con buena opacificación de la arteria pulmonar y sus ramas. No se observan defectos de llene en el árbol arterial pulmonar compatibles con trombos. Tronco de la arteria pulmonar de 24 mm de diámetro. Relación VD/VI < 1. Ambos valores en rango normal. Grandes vasos mediastínicos de trayecto y calibre normales. Ateromatosis cálcica aórtica y de arterias coronarias. Corazón de tamaño normal. Calcificaciones del anillo valvular mitral. Leve cantidad de líquido pericárdico. Pequeña adenopatia pretraqueal, mide 12mm. Nódulos tiroideos bilaterales, el mayor a derecha de 27 mm. Hernia hiatal por deslizamiento. No se observa derrame pleural. Árbol traqueo-bronquial principal permeable. Pulmones adecuadamente insuflados, sin imágenes de condensación ni nódulos. Densidades lineales de aspecto cicatricial en lóbulos inferiores, lóbulo medio y LSI. Esqueleto torácico sin alteraciones significativas.
Impresión: Examen sin evidencias de tromboembolismo pulmonar. Ateromatosis cálcica aórtica y de arterias coronarias. Nódulos tiroideos Hernia hiatal por deslizamiento. Pequeña adenopatia mediastinica.